DESCRIPCIÓN DE HALLAZGOS: Examen limitado por artefacto de movimiento respiratorio y adquisición en espiración. Vía aérea principal permeable. No se observa focos de condensación ni nódulos pulmonares sospechosos. Tenue opacidad en vidrio esmerilado en la periferia del segmento basal posterior del lóbulo inferior izquierdo, inespecífica. Derrame pleural bilateral moderado, mayor a derecha, con densidad de líquido. Aumento de calibre del tronco de la arteria pulmonar hasta 33 mm. Corazón aumentado de tamaño en forma global. Calcificación en arterias coronarias. Leve cantidad de líquido pericárdico. Calcificaciones en válvula mitral. Aorta de calibre conservado, con placas de ateroma calcificadas parietales y en troncos supraaórticos. Linfonodos mediastínicos de hasta 10 mm en la región paratraqueal derecha. Hernias diafragmáticas posterior con contenido adiposo. Aumento de densidad del tejido adiposo subcutáneo tóraco-abdominal, compatible con edema. Aplastamientos vertebrales multisegmentarios dorsales inferiores y lumbares.
IMPRESIÓN: Derrame pleural moderado bilateral, mayor a derecha. Cardiomegalia. Ateromatosis cálcica aórtica y de arterias coronarias. Aumento de calibre del tronco de la arteria pulmonar.